Hallazgos:
Árbol tráqueo-bronquial principal permeable. Pequeños nódulos pulmonares subpleurales de 3 mm en lóbulos medio, inferior derecho (imágenes 139 y 174) y lóbulo inferior izquierdo (imagen 167). No se observa nódulos sospechosos. No se identifica derrame pleural. Corazón de tamaño normal. Pericardio sin alteraciones. Grandes vasos mediastínicos de trayecto y calibre conservado. Placas de ateroma parietales aórticas. No se identifica linfonodos mediastínicos ni hiliares mayores a 10 mm. Adenopatías axilares y retropectorales bilaterales, la mayor a izquierda, de 19 mm. También son visibles adenopatías supraclaviculares de hasta 11 mm. No se observa lesiones óseas traumáticas ni destructivas en el esqueleto óseo torácico. Aumento de tamaño difuso de la glándula tiroides.

Impresión diagnóstica:
Adenopatías axilares, supraclaviculares e interpectorales bilaterales. Ateromatosis aórtica. Bocio.